Hallazgos: Examen técnicamente adecuado, con buena opacificación de la arteria pulmonar y sus ramas. No se observan defectos de llene en el árbol arterial pulmonar compatibles con trombos. Tronco de la arteria pulmonar de 24 mm de diámetro. Cámaras cardiacas de tamaño conservado, con relación VD/VI < 1. Grandes vasos mediastínicos sin alteraciones. No se observan linfonodos mediastínicos aumentados de tamaño. Superficies pericárdica sin alteraciones. Leve a moderado derrame pleural derecho, de borde convexo a nivel del lóbulo inferior, en estrecha relación con el parénquima pulmonar adyacente, con una burbuja aérea en su interior a este nivel. Árbol traqueo-bronquial principal permeable. Pulmones adecuadamente insuflados, sin imágenes de condensación ni nódulos. Esqueleto torácico sin lesiones.
Impresión diagnóstica: Examen sin evidencias de tromboembolismo pulmonar. Leve a moderado derrame pleural derecho.La imagen descrita sugiere corresponder a una loculación del derrame.